TC de tórax

Descripción de hallazgos:
Tráquea y bronquios principales permeables. Parénquima pulmonar de volumen y arquitectura normal, sin nódulos. Superficies pleurales, pericardio sin alteraciones. No hay adenopatías mediastínicas. Corazón y vasos mediastino de calibre y trayecto normal. No se demostró lesiones óseas destructivas.

Impresión diagnóstica:
Sin evidencia de diseminación torácica.